Tomografía computada de tórax
Hallazgos: Tráquea y bronquios permeables. Secreciones en la tráquea y bronquios. Leve engrosamiento bronquial bilateral. Enfisema pulmonar centrolobulillar leve y paraseptal en la regiones superiores. No se observan focos de condensación ni nódulos sospechosos. Bandas atelectásicas subsegmentarias basales bilaterales. Superficies pleurales normales, sin engrosamiento o derrame. Aorta torácica de trayecto y calibre conservado. Placas de ateroma en la pared aórtica y arterias coronarias. Tronco de la arteria pulmonar de calibre normal. Corazón de tamaño normal. Calcificaciones gruesas en el anillo de la válvula mitral y en la válvula aórtica. Leve cantidad líquido pericárdico hacia anterior. No se observan adenopatías hiliares o mediastínicas. Bocio difuso. Estructura ósea sin lesiones infiltrativas. Fracturas costales derechas con signos de consolidación. Engrosamiento de las glándulas suprarrenales. Calcificaciones renales bilaterales y quistes corticales.
Impresión diagnóstica: Signos inflamatorios bronquiales. Enfisema pulmonar. Aterosclerosis aórtica y coronaria. Leve derrame pericárdico. Bocio.